HALLAZGOS:
Árbol traqueo-bronquial permeable. Aumento en extensión del retículo intralobulillar asociado a bronquiectasias y bronquiolectasias por tracción, distribuido en forma difusa. Se han acentuado las áreas en mosaico. No se observan nódulos sospechosos. Quistes aislados en segmento posterior de lóbulo inferior derecho y segmento ántero-medial del lóbulo inferior izquierdo, sin cambios significativos. Superficies pleurales y pericárdicas sin alteraciones. Grandes vasos mediastínicos de trayecto normal. El tronco de la arteria pulmonar mide 36 mm. Corazón de tamaño normal. En relación al LSI se observa una vena anómala que drena en el tronco venoso braquiocefálico izquierdo. Linfonodos paratraqueales inferiores derechos, levemente aumentados de tamaño. No se observan lesiones óseas traumáticas ni destructivas. En imágenes de abdomen superior se observan clips quirúrgicos en lecho vesicular y microlitiasis renales derechas.

IMPRESIÓN:
Enfermedad intersticial pulmonar difusa fibrosa asociada a colagenopatía, con signos de leve progresión. Aumento de calibre del tronco de la arteria pulmonar, que sugiere de hipertensión pulmonar. Drenaje venoso anómalo parcial izquierdo.